TC de tórax

Hallazgos:
Traqueostomía permeable, con cánula in situ. Árbol traqueo-bronquial principal permeable, con engrosamiento de las paredes bronquiales. Nódulo sólido, lobulado, de bordes espiculados que alcanza 24 mm de diámetro mayor, ubicado en el segmento apical del lóbulo superior derecho (Imagen 95), con tenue calcificación lineal. Nódulo sólido peribronquiolar de 9 mm en el segmento posterior del lóbulo superior derecho (Imagen 112), no presente en examen previo. Opacidad pulmonar focal alargada peribronquial de 20 mm en el segmento posterior del lóbulo superior derecho (148), sin cambios. Nódulos calcificados pulmonares bilaterales, benignos. Moderado enfisema de predominio centrolobulillar y bulas apicales de hasta 20 mm, sin cambios significativos. No se observa derrame pleural. Corazón de tamaño normal. Pericardio sin alteraciones. Grandes vasos mediastínicos de trayecto y calibre normales. Ateromatosis aortocoronaria y de vasos supraaórticos. No se observa linfonodos mediastínicos aumentados de tamaño. Linfonodos calcificados subcarinales e hiliares. Esqueleto torácico sin evidencia de lesiones traumáticas ni destructivas. Pequeña hernia hiatal por deslizamiento.

Impresión:
Nódulo pulmonar en el lóbulo superior derecho, sospechoso de una lesión neoplásica. Aparición de otro nódulo del lóbulo superior derecho, de naturaleza indeterminada. Opacidad pulmonar focal del lóbulo superior derecho, estable en tamaño. Moderado enfisema pulmonar. Ateromatosis aortocoronaria y de vasos supraaórticos.